Hallazgos:
Se obtiene contraste adecuado de la arteria pulmonar y sus ramas. No se observa defectos de llene sugerentes de trombos. El tronco de la arteria pulmonar se observa de calibre normal. Cámaras cardíacas de tamaño normal. Relación ventrículo derecho ventrículo izquierdo menor de 1. Se compara con tomografía computada previa del 8 de enero. Se aprecia disminución de las áreas de vidrio esmerilado central , con persistencia del patrón reticular preferentemente cortical, apareciendo bronquioloectasias por tracción en áreas en donde antes no se observaban, sugiriendo desarrollo de fibrosis. Persisten las imágenes de septos engrosados. El árbol tráqueo bronquial principal se observa permeable. No observo derrame pleural.

Impresión diagnóstica:
Examen negativo para tromboembolismo pulmonar. Enfermedad pulmonar intersticial difusa con disminución del componente de vidrio esmerilado y desarrollo de fibrosis cortical.